Informe de TC de tórax
Hallazgos: Aorta torácica de calibre y trayecto conservados en todos sus segmentos. No se observa flap de disección, hematoma intramural ni cambios inflamatorios perivasculares. Presenta las siguientes medidas: - Anillo valvular: 20 mm - Porción sinusal 26 mm - Unión sinotubular: 21 mm - Aorta ascendente: 27 mm - Arco: 25 mm - Istmo: 20 mm Aorta descendente torácica: 21 mm Aumento del diámetro del tronco de la arteria pulmonar, mide 34 mm. No se observa trombos en sus segmentos principales. Corazón de tamaño normal. Superficie pleural y pericardio sin alteraciones. Linfonodos mediastínicos de tamaño conservado. Árbol tráqueo bronquial principal permeable. No se identifica imágenes de condensación ni nódulos pulmonares sospechosos. Esqueleto torácico sin evidencia de lesión traumática o infiltrativa.
Impresión: Dilatación del tronco de la arteria pulmonar.